Hallazgos: Arbol tráqueo bronquial permeable. Opacidad apical derecha, ya visualizada en el examen anterior, sin cambios. Discreta bronquiectasias cilíndricas en el lóbulo superior izquierdo, sin cambios. No se observa condensaciones. Nódulo calcificado de 3 mm. en segmento lingular , sin cambios. No se observa derrame pleural. Grandes vasos mediastínicos de calibre y trayecto normales. Corazón de tamaño normal. Pericardio sin alteraciones. Adenopatía subcarinal de 11 mm. medido en el eje menor, de menor tamaño que en estudio previo. Adenopatía paratraqueal izquierda inferior, sin cambios, de 12 mm. en el eje menor. Adenopatía pre-traqueal inferior derecha de 16 mm., sin cambios. Adenopatía hiliar derecha de 10 mm.
Impresión: Las adenopatías mediastínicas e hiliares permanecen en su mayoria estables, algunas han disminuido levemente con respecto al examen anterior.